Tomografía computada de tórax

Hallazgos:
Tráquea y bronquios principales permeables. No observo bronquiectasias. Pulmones poco insuflados, pequeño foco de condensación en segmento medial del lóbulo medio, con broncograma aéreo. Nódulo parcialmente calcificado del lóbulo inferior izquierdo de 8 mm (imagen 150). No observo lesiones pulmonares cavitarias. Derrame pleural derecho bilateral, laminar. Extensa calcificación de arterias coronarias y aorta torácica. No observo adenopatías hiliares o mediastínicas. Vía venosa central por vía yugular derecha con extremo distal en vena cava superior. En imagen de abdomen superior se observa leve ascitis periesplénica.

Impresión:
Pequeño foco de condensación del lóbulo medio. Ateromatosis cálcica aórtica y coronaria, cardiomegalia. Mínimo derrame pleural bilateral. Pequeño nódulo pulmonar parcialmente calcificado, de naturaleza indeterminada.